Tomografía computada de tórax
Hallazgos: Árbol traqueo-bronquial principal permeable. Aparición de algunas opacidades alveolares en los segmentos apicoposterior del LSI y en basal posterior LID. Los numerosos nódulos pulmonares bilaterales, así como las adenopatías mediastínicas e hiliares bilaterales, cervicales inferiores y paraesofágicas, se mantienen sin variaciones significativas. Enfisema centrolobulillar. Aumento de calibre del tronco de la arteria pulmonar. Corazón aumentado de tamaño, con signos de sobrecarga derecha. Leve mayor engrosamiento septal y cisural. Se ha agregado derrame pleural bilateral leve y mínimo derrame pericárdico. Enfisema pulmonar paraseptal y centrolobulillar bilateral, sin cambios. Lesiones óseas mixtas en esqueleto torácico, sin variaciones. Resto del examen sin nuevos hallazgos relevantes.
Impresión diagnóstica: Algunos signos de congestión pulmonar. Aparición de focos de relleno alveolar bilaterales de aspecto inflamatorio. Resto del examen sin cambios significativos.